TOMOGRAFÍA COMPUTADA DE TÓRAX

HALLAZGOS:
Árbol traqueobronquial principal permeable. No se observan focos de condensación ni nódulos pulmonares sospechosos. Superficies pleurales y pericardio sin alteraciones. No se observa derrame pleural. Corazón de tamaño normal. Grandes vasos mediastínicos de trayecto calibre normal. Tronco de la arteria pulmonar mide 28 mm de diámetro. Leve ateromatosis cálcica aórtica y de vasos supraaórticos. No se observan linfonodos mediastínicos aumentados de tamaño. Tiroides aumentada tamaño en forma difusa. Esqueleto óseo torácico sin lesiones de aspecto agresivo.

IMPRESIÓN:
Examen negativo para neumonía. Ateromatosis cálcica aórtica y de vasos supraaórticos. Aumento del tamaño tiroideo.